Informe de TC de tórax

Hallazgos:
Tórax con aumento de diámetro anteroposterior. Árbol traqueo-bronquial principal permeable. Pulmones adecuadamente insuflados, sin imágenes de condensación. Nódulos pulmonares izquierdos pequeños, el mayor de ellas con atenuación en vidrio esmerilado 4mm ubicado en el lóbulo inferior izquierdo segmento superior basal (imagen 190). Superficies pleurales y pericardio sin alteraciones. Corazón de tamaño normal. Nódulo calcificado de 7mm en tejido adiposo epicárdico. Grandes vasos mediastínicos de trayecto y calibre normales. Placas de calcio en la pared aórtica y arterias coronarias. No se observan linfonodos mediastínicos aumentados de tamaño. Esqueleto torácico sin lesiones traumáticas ni infiltrativas evidentes.

Impresión diagnóstica:
Pequeños nódulos pulmonares izquierdos de hasta 4mm, inespecíficos. Aterosclerosis aórtica y coronaria.